TC de tórax

Hallazgos:
Árbol tráqueo-bronquial principal permeable. Pulmones bien insuflados, con algunas opacidades parcheadas en vidrio esmerilado bilaterales y foco de condensación en el segmento superior del lóbulo inferior izquierdo. No se observa derrame pleural. No se observa linfonodos mediastínicos aumentados de tamaño. Aorta elongada y de trayecto tortuoso con calcificaciones parietales. Se observa aneurisma de la aorta ascendente alcanzando 5.7 cm a nivel de la unión sinotubular. Calcificaciones coronarias. Corazón de tamaño normal. Dilatacion esofágica en toda su extension torácica, con presencia de nivel hidroaéreo. Engrosamiento parietal circunferencial en el tercio distal de contorno liso, asociado a la dilatación, con cambio abrupto de calibre a nivel de la unión gastroesofágica. No se observa una masa definida, lo que hace sospechar una obstrucción funcional o inflamatoria.

Impresión diagnóstica:
Obstrucción del esófago a nivel de la unión esofagogástrica. Aneurisma de la aorta ascendente. Las alteraciones visibles en el parénquima pueden ser secundarias e fenómenos de aspiración.